Tomografía computada de tórax

Descripción de hallazgos:
Árbol tráqueo-bronquial principal permeable. Grandes vasos mediastínicos de trayecto y calibre normal. Pulmones bien insuflados, sin imágenes de condensación ni nódulos. No se observa derrame pleural. No se observa linfonodos mediastínicos aumentados de tamaño. Corazón de tamaño normal. Ausencia de lóbulo tiroideo izquierdo. Nódulos en lóbulo tiroideo derecho.

Impresión diagnóstica:
Nódulos en lóbulo tiroideo derecho.